Informe de TC de tórax

Hallazgos:
Tráquea y bronquios principales permeables. Parénquima pulmonar de volumen normal, presenta atenuación moderadamente inhomogénea, lo que no ha variado respecto control previo. Se realizan cortes en espiración que demuestran atrapamiento aéreo significativo. No se observan masas pulmonares ni áreas de consolidación. Superficies pleurales, pericardio sin alteraciones. Nódulo subpleural de 3 mm en lóbulo superior izquierdo (imagen 123) sin cambios. El corazón y vasos del mediastino son de calibre y trayecto normal, moderado ateroma de la aorta torácica. No hay adenopatías mediastínicas. Divertículo traqueal posterolateral derecho, sin significado patológico y sin cambios. No se demostró lesiones óseas de tipo destructivas.

Impresión diagnóstica:
No hay evidencia de diseminación torácica de primario conocido. Pequeño nódulo pulmonar de aspecto benigno, estable. Significativo atrapamiento aéreo, posiblemente en contexto de patología de vía aérea pequeña, sin cambios. Ateromatosis aórtica.